TC DE TÓRAX
HALLAZGOS: Examen técnicamente adecuado, con buena opacificación de Aorta torácica y arteria pulmonar No se observan defectos de llene en el árbol arterial pulmonar compatibles con trombos. Tronco de la arteria pulmonar de 24mm de diámetro. Cámaras cardiacas de tamaño conservado, con relación VD/VI < 1. Grandes vasos mediastínicos sin alteraciones. No se observan linfonodos mediastínicos aumentados de tamaño. Superficies pleurales y pericardio sin alteraciones. Árbol traqueo-bronquial principal permeable. Pulmones adecuadamente insuflados, sin imágenes de condensación Nódulo sólido de 3mm en segmento lateral del LM Nódulo de 2mm en segmento anterior de LSI Nódulo sólido de 3mm en segmento basal lateral izquierdo. Esqueleto torácico sin lesiones.
IMPRESIÓN: Nódulos pulmonares bilaterales de naturaleza indeterminada.